TOMOGRAFÍA COMPUTADA DE TÓRAX
HALLAZGOS: Examen técnicamente adecuado, con buena opacificación de la arteria pulmonar y sus ramas. No se observan defectos de llene en el árbol de la arteria pulmonar compatibles con trombos. El tronco de la arteria pulmonar mide 28 mm de diámetro. Cámaras cardíacas de tamaño conservado, con relación VD/VI <1. Pericardio sin alteraciones. Árbol traqueobronquial principal permeable. Atelectasia subsegmentaria en el segmento superior del lóbulo inferior derecho y atelectasias de los segmentos basales posteriores de ambos lóbulos inferiores. No se observan focos de condensación ni nódulos pulmonares de aspecto sospechoso. No se observa derrame pleural. No se identifican adenopatías hiliares o mediastínicas. Estructura ósea sin lesiones de aspecto agresivo.
IMPRESIÓN: Examen sin evidencia de tromboembolismo pulmonar. Atelectasias subsegmentarias y segmentarias basales posteriores bilaterales.